Informe de TC de tórax

Hallazgos:
Árbol traqueo bronquial principal permeable. Enfisema centrolobulillar de predominio apical bilateral y enfisema paraseptal de predominio en lóbulos medios, de similar cuantía que en examen previo. Opacidades reticulares intralobulillares asociado a bronquioectasias y bronquiolectasias por tracción. Panalización bilateral, de distribución periférica, con un gradiente apico basal, mayor hacia las bases y a derecha de similar cuantía que en examen previo. Han desaparecido imágenes de relleno alveolar periférico en la región panalizada del lóbulo inferior derecho, persistiendo solo engrosamiento de las paredes de los quistes. Superficies pleurales y pericardio sin alteraciones. No se observa derrame pleural. Corazón de tamaño normal. Ateromatosis calcificada a nivel de la aorta, vasos supra aórticos y arterias coronarias. Dilatación de aorta ascendente mide 45 mm de diámetro, sin cambios. Tronco de la arteria pulmonar de calibre normal Adenopatía paratraqueal inferior derecha de 14 mm, sin cambios. No se identifica lesiones óseas traumáticas ni destructivas.

Impresión diagnóstica:
Resolución casi completa del imagen de relleno alveolar periférico en el lóbulo inferior derecho. Enfisema asociado a fibrosis tipo UIP sin cambios. Adenopatía paratraqueal inferior derecha, sin cambios. Ateromatosis aorto coronaria y de vasos supra aórticos.